Tomografía computada de tórax

Hallazgos:
Vía aérea central permeable. Material de sutura en el lóbulo medio y lóbulo inferior derecho. Finas bandas atelectásicas peribroncovasculares que contactan la superficie pleural en todos los lóbulos pulmonares, mayor en el lóbulo inferior derecho, en este último con mínima condensación, determinan algunas bronquiolectasias por tracción y no han variado significativamente respecto a cortes del tórax de tomografía de abdomen de julio de 2019. Pequeños focos parcheados de vidrio esmerilado peribroncovasculares, de predominio en lóbulos superiores. No se observa nódulos sospechosos. No se observa derrame pleural ni pericárdico. Corazón de tamaño normal. Grandes vasos mediastínicos de trayecto calibre normales. No se observan adenopatías mediastínicas, hiliares ni axilares. Tampoco se identifica lesiones óseas destructivas.

Impresión diagnóstica:
Pequeños focos de vidrio esmerilado y bandas atelectásicas peribroncovasculares bilaterales, posiblemente residuales de enfermedad de base referida.